Informe de TC de tórax

Hallazgos:
Árbol traqueo-bronquial principal permeable. No se observa imágenes de condensación ni nódulos pulmonares sospechosos. Trazas de enfisema centrolobulillar. Fina banda cicatricial en el segmento lateral del lóbulo medio. Superficies pleurales y pericardio sin alteraciones. Grandes vasos mediastínicos de trayecto normal. Arteria pulmonar de 29 mm de diámetro. Corazón de tamaño normal. No se observan adenopatías mediastínicas ni hiliares. No se identifica lesiones óseas traumáticas ni destructivas en el esqueleto torácico. Pequeños nódulos hipodensos tiroideos izquierdos.

Impresión:
Sin hallazgos de significado patológico específico.